Hallazgos: Tráquea y bronquios principales permeables. Pulmones poco insuflados, no se observa imágenes de condensación. Cambios fibrosos localizados en relación al lóbulo medio e inferior derechos. Nódulo ovalado, bien delimitado del lóbulo inferior derecho de 10 x6 mm (imagen 142) sin variación respecto a estudio previo. No se observa derrame pleural. Corazón de tamaño normal. No se observa derrame pericárdico. Grandes vasos mediastínicos de calibre y trayecto habitual. No se observan linfonodos mediastínicos mayores de 10 mm. Esofagectomía y ascenso gástrico, engrosamiento inespecífico a nivel de plano de sutura, que pudiera formar relación con falta de distensión.
Impresión: Nódulo pulmonar derecho, sin cambios respecto a estudio previo. Engrosamiento inespecífico en relación al área de anastomosis de estómago ascendido.